Hallazgos:
Corazón de tamaño normal. Relacion VD/VI menor a 1. Tronco de la arteria pulmonar de calibre normal, mide 29 mm. No se observan defectos de llenado sugerentes de trombo hasta ramas segmentarias. Grandes vasos mediastínicos de trayecto y calibre normal, permeables. No se observa linfonodos mediastínicos aumentados de tamaño. Árbol tráqueo-bronquial principal permeable. Pulmones bien insuflados, sin sombras de condensación ni nódulos. No se observa derrame pleural.

Impresión:
Examen sin hallazgos patológicos.